TC de tórax
Hallazgos: Árbol traqueobronquial principal permeable. Pulmones poco insuflados, con moderado enfisema centrolobulillar de predominio lóbulos superiores. Tenues opacidades centrolobulillares en vidrio esmerilado, consistente con bronquiolitis respiratoria. Nódulos en el campo pulmonar derecho con características de linfonodo, de entre 3 y 5 mm ( imagen 158, 161, 186, 195). Escasas imágenes de impactación mucosa bronquial. No observo derrame pleural ni pericárdico. Corazón y vasos mediastino de calibre y trayecto normal, moderada calcificación ateromatosa de la aorta y las coronarias.
Impresión diagnóstica: Nódulos pulmonares con características de linfonodo. Ateromatosis aórtica y coronaria, dilatación de aorta ascendente. Enfisema, signos de bronquiolitis respiratoria en espectro de patología asociada al hábito tabáquico.